TOMOGRAFÍA COMPUTADA DE TÓRAX

DESCRIPCIÓN DE HALLAZGOS:
Aorta torácica de calibre y trayecto conservados en todos sus segmentos. Segmento Medida (mm) Anillo valvular aórtico 23 Porción sinusal 33 Unión sino-tubular 25 Aorta ascendente proximal 30 Aorta ascendente distal 34 Arco aórtico transverso 28 Arco aórtico distal 26 Istmo 26 Aorta descendente proximal 27 Aorta descendente distal 34 Ateromatosis cálcica de la aorta torácica. Tronco de la arteria pulmonar de 20 mm de diámetro. Corazón de tamaño normal. No se observa adenopatías mediastínicas. Algunos linfonodos mediastínicos calcificados. Superficies pleurales y pericardio sin alteraciones. Árbol traqueo-bronquial principal permeable. No se identifican imágenes de condensación. Nódulos calcificados en el segmento anterior del LSI y en el posterior del LID, benignos. Esqueleto torácico sin lesiones traumáticas ni infiltrativas.

IMPRESIÓN:
Leve dilatación aneurismática de aorta descendente distal, sin signos de complicación. Resto del estudio sin otros hallazgos de significado patológico.